HALLAZGOS: Árbol traqueo bronquial principal permeable. Parénquima pulmonar de volumen y arquitectura conservados. No se demostró nódulos pulmonares sospechosos. El corazón y los vasos mediastínicos son de calibre y trayecto normal no apreciando linfoadenopatías en el mediastino. No hay alteración de la pleura, ni el pericardio. Nódulos sólidos intratorácico de lóbulo izquierdo del tiroides , de 4 cm. Nódulo en cuadrante externos de mama izquierda, de aproximadamente 2 cm.
IMPRESIÓN DIAGNÓSTICA: No observo evidencia de diseminación torácica de primario conocido. Nódulo mama izquierda. Se sugiere evaluación complementaria con mamografía. Nódulo tiroideo izquierdo. Se sugiere evaluación complementaria con ultrasonido.